TC de tórax

Hallazgos:
Árbol traqueo-bronquial principal permeable, con secreciones traqueales. No se observan imágenes de condensación ni nódulos sospechosos. Ha aumentado el derrame pleural derecho, actualmente de moderada cuantía. Derrame pleural izquierdo de leve cuantía, sin cambios. Atelectasia del lóbulo inferior derecho y de los segmentos basales del lóbulo inferior izquierdo, sin cambios significativos. Pericardio sin alteraciones. Corazón de tamaño normal. Grandes vasos mediastínicos de trayecto y calibre normales. No se observan linfonodos mediastínicos aumentados de tamaño. Esqueleto torácico sin lesiones traumáticas ni infiltrativas evidentes. Catéter yugular derecho, con extremo en vena cava superior. Nódulo tiroideo izquierdo, sin cambios.

Impresión:
Aumento del derrame pleural derecho, actualmente de moderada cuantía. Derrame pleural izquierdo leve. Atelectasia lóbulo inferior derecho y segmentarias basales del lóbulo del izquierdo, sin cambios.